Descripción de hallazgos:
Árbol tráqueo bronquial permeable. No se observa foco de condensación ni nódulos. Superficies pleurales y pericardio sin alteraciones. Corazón de tamaño normal. Grandes vasos mediastínicos de trayecto y calibre habituales. No se observa linfonodos mayores a 10 mm. Esqueleto torácico sin lesiones destructivas. Reservorio subcutáneo en pectoral mayor derecho, con extremo distal en vena cava superior. Tiroides con imagen hipodensa en el lóbulo izquierdo de 6 mm.

Impresión:
Examen sin evidencias de diseminación torácica de primario conocido.